INFORME DE TC DE TÓRAX
HALLAZGOS: Árbol traqueo-bronquial principal permeable. Múltiples focos parenquimatosos de opacidades en vidrio esmerilado, bilaterales, periféricos, algunos nodulares y en todos los lóbulos pulmonares con focos de condensación sub pleurales y mayor hacia las bases pulmonares, con algunos signos de organización. No se observa derrame pleural. Corazón de tamaño normal. Superficie pericárdica sin alteraciones. Placas de ateroma calcificadas en arterias coronarias. Tronco de la arteria pulmonar dilatado, mide hasta 32 mm. Restos de los grandes vasos mediastínicos de calibre conservado. Placas de ateroma calcificadas en aorta y vasos supraaórticos. No se observan linfonodos mediastínicos ni axilares aumentados de tamaño. En el esqueleto torácico no se observan lesiones óseas destructivas. Cambios degenerativos en la columna dorsal. Densidad hepática disminuida en forma difusa.
IMPRESIÓN: Neumonía multifocal, con hallazgos altamente sospechosos de neumonía COVID 19. Tronco de la arteria pulmonar dilatado. Ateromatosis aórtica, en los vasos supraaórticos y coronarios. Esteatosis hepática.